TC de tórax
Descripción de hallazgos: Árbol traqueo-bronquial principal permeable. Engrosamiento difuso pared tráquea superior. Adyacente al aspecto posterolateral de la tráquea se observa imagen sacular de 23 mm de diámetro, con pared captante, de contenido liquido y burbujas de gas en su interior, asociado a discreto aumento de la atenuación de la grasa adyacente. Tenues densidades micronodulares centrolobulillares en LSD. No se observan imágenes de condensación. Nódulos calcificados de hasta 4 mm de diámetro en el segmento apical del LSD (imagen 68) y apicoposterior del LSI (imagen 82), de aspecto benigno. Engrosamiento pleural derecho, liso asociada a calcificación gruesa en su espesor a nivel del lóbulo medio. Derrame laminar ipsilateral. Lo anteriormente descrito condiciona una disminución de volumen de pulmón derecho e impresiona de aspecto secuelar. Sin engrosamiento ni derrame pleural izquierdo No se observa derrame pericardico. Corazón de tamaño normal. Grandes vasos mediastínicos de trayecto y calibre normales. No se observan linfonodos mediastínicos aumentados de tamaño. Esqueleto torácico sin lesiones traumáticas ni infiltrativas evidentes.
Impresión: Engrosamiento pleural derecho de aspecto secuelar. Divertículo cervical inferior derecho de aparente origen traqueal, con algunos signos inflamatorios asociados. Tenues densidades centrolobulillares derechas.